Tomografía computada de tórax

Hallazgos:
Examen técnicamente adecuado, con buena opacificación de la arteria pulmonar y sus ramas. Trombo en la bifurcación de la arteria interlobar derecha con oclusión completa de la rama para lóbulo inferior derecho y oclusión parcial de la rama para el lóbulo medio. Se identifica otro defecto de llene parcial en la rama para el segmento superior del lóbulo inferior izquierdo. Tronco de la arteria pulmonar de 27 mm de diámetro. Cámaras cardiacas de tamaño conservado, con relación VD/VI < 1. Grandes vasos mediastínicos sin alteraciones. Adenopatías perihiliares derechas de hasta 5 mm y adenopatías mediastínicas paratraqueal inferior derecha y subcarinal de hasta 12 mm. Superficies pleurales y pericardio sin alteraciones. Árbol traqueo-bronquial principal permeable. En el lóbulo inferior derecho se identifican múltiples áreas en vidrio esmerilado e imagen de condensación del segmento basal medial y anterior. Atelectasias subsegmentarias de ambos lóbulos inferiores. No observo nódulos ni masas. Esqueleto torácico sin lesiones.

Impresión:
Tromboembolismo pulmonar de rama del lóbulo inferior derecho y medio y en rama para el segmento superior del lóbulo inferior izquierdo. Sin signos de sobrecarga derecha. Áreas en vidrio esmerilado y foco de condensación del lóbulo inferior derecho, sugerentes de áreas de hipoperfusión e infarto pulmonar. Atelectasias subsegmentarias basales bilaterales. Adenopatías mediastínicas y perihiliares a derechas.